Hallazgos:
Vía aérea central permeable. Traqueocele posterolateral derecho de 5 mm. Bronquiectasias cilíndricas y varicosas bilaterales, predominantes en lóbulo medio. Impactaciones mucosas en vía aérea distal. Atelectasia crónica parcial del lóbulo medio. Nódulos centrolobulillares con morfología en “árbol en brote” en lóbulo medio y lóbulo inferior derecho, asociados a pequeños focos de condensación información del lóbulo inferior derecho y segmento basal posterior del lóbulo inferior izquierdo. Trazas de enfisema centrolobulillar bilateral, sin cambios. Áreas de atrapamiento aéreo en lóbulo medio y lóbulos inferiores. No se observa derrame pleural ni neumotórax. Corazón de tamaño normal, sin derrame pericárdico. Calcificaciones en arterias coronarias. Grandes vasos mediastínicos permeables, de calibre conservado. No se observan adenopatías mediastínicas. Sin evidencias de lesiones óseas destructivas. Imagen esclerotica de 5 mm en el cuerpo vertebral de T9, sin cambios. Clips quirúrgicos lecho vesicular. Dilatación de la vía biliar de hasta 9 mm en colédoco.

Impresión:
Signos de bronquiolitis infecciosa en lóbulo medio, lóbulo inferior derecho y en menor medida lóbulo inferior izquierdo, mayor que en el examen previo. Entre los diagnósticos diferenciales, considerar Mycobacterias no TBC. Bronquiectasias bilaterales, bronquiolitis constrictiva y atelectasia crónica del lóbulo medio. Ateromatosis coronaria.